TC DE TÓRAX

HALLAZGOS:
Árbol traqueo-bronquial principal permeable. Pequeño nódulos centrolobulillares con aspecto de árbol en brote en el segmento posterior del lóbulo superior derecho, aislado. Adecuada insuflación pulmonar. Enfisema centroacinar, de predominio en lóbulos superiores. Nódulo sólido de 4 mm en el segmento anterior del lóbulo superior derecho (imagen 123) que debe corresponder al nódulo descrito previamente. Además se visualizan otros pequeños nódulos de menor tamaño en ambos lados. El tronco de la arteria pulmonar mide 25 mm. Enfermedad ateromatosa mixta del arco aórtico y aorta descendente, en donde se visualizan placas gruesas y de contorno irregular. Corazón de tamaño normal. Pericardio sin alteraciones. Pleura sin alteraciones. Esófago torácico normal Espondilosis dorsal multisegmentaria. Pared torácica sin alteraciones.

IMPRESIÓN:
Pequeños pulmonares de aspecto indeterminado, el mayor de 4 mm en el lóbulo superior derecho. Enfisema centroacinar con predominio en lóbulos superiores. Enfermedad ateromatosa mixta de la aorta.